Tomografía computada de tórax

Hallazgos:
Arbol tráqueo bronquial principal permeable, hay ocupación parcial de bronquio lobar inferior izquierdo por secreciones, la valoración del parénquima pulmonar se ve limitada por artefacto de movimiento respiratorio. No observo focos de condensación. Atelectasia pasiva de segmentos basales de ambos lóbulos inferiores. Derrame pleural bilateral de leve a moderada cuantía. Líquido laminar retro-esternal y mediastínico, cerclaje de alambre esternal y clips de cirugía de re-vascularización miocárdica. Arco aórtico con moderada ateromatosis. Leve derrame pericárdico. En los cortes que incluye abdomen se advierte leve ascitis perihepática periesplénica y moderada cantidad de líquido peripancreático. Sonda enteral por esófago torácico con extremo distal dirigido al abdomen.